Tomografía computada de tórax
Descripción de hallazgos: Control SDRA. Se compara con tomografía del día previo. Hallazgos. Vía aérea principal permeable, con secreciones en la tráquea y bronquio fuente derecho. Se ha reposicionado el tubo traqueal, actualmente bien situado a 34 mm de la carina. Los focos de condensación extensos descritos en el examen previo reciente actualmente sólo corresponden a opacidades en vidrio esmerilado, en similar distribución. Atelectasia parcial de los lóbulos inferiores Derrame pleural leve, de similar cuantía. No se observa neumotórax. Resto del estudio sin cambios significativos.
Impresión: Significativa resolución de los focos de condensación bilaterales, concordante con la evolución de un distress respiratorio.